Descripción de hallazgos: Vía aérea principal permeble. Pequeños quistes aéreos aislados en segmento anterior del LSI (imágenes 97 y 111), subpleural izquierdo de 5 mm (imagen 86) y pericisural derecho de 4 mm (imagen174), sin cambios. Significativa resolución de los extensos focos neumónicos visibles previamente, persistiendo tenues opacidades en vidrio esmerilado de aspecto residual en todos los lóbulos pulmonares. Nódulo sólido de 4 mm pericisural izquierdo sin cambios (imagen 109). No se observa nódulos sospechosos. Superficies pleurales y pericardio sin alteraciones. Corazón de tamaño normal. Grandes vasos mediastínicos de trayecto y calibre normal. No se observa adenopatías mediastínicas. Tampoco se identifican lesiones óseas de aspecto agresivo.
Impresión diagnóstica: Resolución prácticamente completa de la neumonía multifocal, persistiendo tenues opacidades en vidrio esmerilado de aspecto residual que pudiesen ser aún reversibles. Resto sin cambios significativos que consignar.